Tomografía computada de tórax

Descripción de hallazgos:
Árbol tráqueo-bronquial principal permeable. Engrosamiento bilateral de las paredes bronquiales. Algunas áreas de enfisema centrolobulillar, mayor en lóbulos superiores. Banda atelectásica en língula. Tenue patrón de atenuación en mosaico pulmonar bilateral, con menor número de estructuras vasculares en las áreas hipodensas. Algunos nódulos pulmonares sólidos bilaterales, el mayor de 6 mm ubicado en segmento basal lateral del lóbulo inferior izquierdo. No se observa derrame pleural ni neumotórax. Dilatación de aorta ascendente hasta 40 mm. Ateromatosis cálcica aórtica. Corazón de tamaño normal. Leve cantidad de líquido pericárdico. Linfonodos mediastínicos de tamaño normal. Imágenes hipodensas de hasta 12 mm en hígado, posiblemente quísticas. Pequeña hernia diafragmática posterior derecha con contenido adiposo.

Impresión:
Enfisema pulmonar. Nódulos pulmonares bilaterales de naturaleza indeterminada. Algunos signos de bronquiolitis constrictiva. Dilatación de aorta ascendente. Ateromatosis cálcica aórtica.